Hallazgos: Artefacto de movimiento respiratorio y estudio en espiración, lo que degrada la calidad de la imagen. Adecuado contraste de arteria pulmonar y ramas principales. No se observa defecto de llene sugerentes de trombos hasta las ramas segmentarias. Tronco de la arteria pulmonar de calibre normal. Corazón de tamaño conservado, con una relación VD-VI menor a 1. Aorta torácica de calibre normal. Linfonodos mediastínicos de tamaño normal. Vía aérea principal permeable. Focos de condensación en la periferia del segmento lingular inferior y de los lóbulos inferiores. Nódulo de 6 mm en segmento medial del lóbulo medio. No se observa derrame pleural ni neumotórax.
Impresión diagnóstica: Examen sin evidencias de tromboembolismo pulmonar. Focos de condensación en língula y lóbulos inferiores. Nódulo pulmonar del lóbulo medio de naturaleza indeterminada.